TC de tórax

Hallazgos:
Vía aérea principal permeable. No se observa focos de condensación. Pequeños nódulos pulmonares bilaterales de hasta 3 mm (al menos 6). Nódulo sólido de 5 mm en el segmento basal posterior del lóbulo inferior derecho (im 226). Nódulo en vidrio esmerilado de 7 mm en el segmento anterior del lóbulo superior derecho (imagen 135). Tenues opacidades en vidrio esmerilado en el lóbulo medio, posiblemente inflamatorias. No se observa derrame pleural. Superficie pleural lisa. Grandes vasos mediastínicos permeables y de calibre normal, con placas de ateroma parcialmente calcificadas parietales aórticas. Corazón de tamaño normal. Calcificaciones en arterias coronarias. No se observa derrame pericárdico. Linfonodo subcarinal de 14 mm. Linfonodos hiliares izquierdos de hasta 10 mm. Pequeña hernia hiatal por deslizamiento. Tiroides de tamaño normal, con pequeños nódulos hipodensos bilaterales. Esqueleto torácico sin lesiones infiltrativas. Nódulo mamario izquierdo con gruesa calcificación, de 9 mm.

Impresión diagnóstica:
Nódulo subsólido en lóbulo superior derecho. Se sugiere controlar en 3 meses. Pequeños nódulos pulmonares bilaterales de naturaleza indeterminada. Adenopatías subcarinal e hiliares izquierdas. Ateromatosis aortocoronaria. Pequeña hernia hiatal. Nódulos tiroideos.